INFORME DE TC DE TÓRAX
HALLAZGOS: Adecuada opacificación de la arteria pulmonar y de sus ramas principales. Pequeño defecto de llene central en rama subsegmentaria de la língula superior, sugerente de tromboembolismo pulmonar. Tronco de la arteria pulmonar de calibre conservado, mide en 27 mm. Cámaras cardíacas aumentadas de tamaño, con dilatación biauricular y del VI. Relación VD/ VI menor de 1. Leve derrame pericárdico. Moderado a severo derrame pleural derecho y leve izquierdo, con densidad líquida y sin signos de loculación. Asocia atelectasias subsegmentarias en el aspecto posterior del campo pulmonar derecho. Engrosamiento liso septal y del plano cisural asociado a vidrio esmerilado difuso bilateral, mayor en los sitios adyacentes al derrame, de aspecto congestivo. No identifico focos de condensación ni nódulos sospechosos. Vía aérea central principal permeable. Linfonodos mediastínicos menores de 10 mm. Esqueleto torácico sin lesiones agresivas.
IMPRESIÓN: Tromboembolismo pulmonar subsegmentario lingular de aspecto reciente, sin signos de sobrecarga ventricular derecha. Severa cardiomegalia. Leve derrame pericárdico. Derrame pleural bilateral, siendo moderado - severo a derecha. Signos de congestión pulmonar.